Tomografía computada de tórax

Descripción de hallazgos:
Al comparar con estudio previo han regresado la mayoría de los defectos de llene que se observaban en ambos campos pulmonares, persistiendo uno de estos más destacado en el segmento medial del lóbulo medio. El tronco de la arteria pulmonar se observa levemente dilatado, mide 3.2 cm. Llama la atención el aumento de diámetro de las cavidades cardíacas derechas, especialmente el ventrículo con una relación ventrículo derecho-ventrículo izquierdo igual a 1. Aorta y grandes vasos supraaórticos con placas de ateroma en su pared. En el parénquima se observan algunas opacidades lineales de aspecto atelectásico y un foco de condensación en el lóbulo medio que ha disminuido al comparar con estudio anterior. No se han agregado otros focos de condensación. No se observan linfonodos hiliares o mediastínicos aumentados de tamaño. Glándula tiroides aumentada de tamaño en forma difusa y con gruesas calcificaciones en su espesor.

Impresión:
Control tromboembolismo pulmonar, con disminución de los defectos de llene visible en estudio previo. Hallazgos tomográficos de hipertensión pulmonar y sobrecarga ventricular derecha. Pequeño foco de infarto pulmonar de menor diámetro que en estudio anterior. Ateromatosis aórtica. Bocio difuso.